Descripción de hallazgos:
Persiste la visualización de una masa hiliar derecha que oblitera el bronquio para el lóbulo superior, y compromete el bronquio lobar, en mayor magnitud que en estudio previo comprometiendo éste en la región más central y rodeándolo casi completamente que se extiende también hacia el bronquio intermediario, lo que no era tan destacado en el estudio anterior. El compromiso mediastínico superior permanece sin variaciones significativas con la extensión de esta masa hacia la región superior desplazando y comprimiendo la tráquea por la región posterior y lateral izquierda. La vena cava superior se observa significativamente disminuida de calibre y está interrumpido el trayecto del cayado de la vena acigos, por lo cual el drenaje se realiza a través de colaterales. La arteria pulmonar derecha se observa disminuida de calibre. Corazón y aorta de configuración y calibre conservado. Leve derrame pericárdico. En el parénquima pulmonar persiste una atelectasia completa del lóbulo superior derecho y los nódulos pulmonares visibles, sin variaciones significativas. Ha aparecido derrame pleural derecho de leve a moderada cuantía.

Impresión:
Ca pulmonar derecho con leve aumento del compromiso hiliar que se extiende hacia el bronquio fuente y bronquio intermediario. Atelectasia completa del lóbulo superior derecho obstructiva. Compromiso mediastínico sin variaciones importantes, con disminución significativa del calibre de la vena cava superior. Metástasis pulmonares sin variaciones. Aparición de derrame pleura derecho y leve derrame pericárdico.